Informe de TC de tórax
Hallazgos: Examen con artefacto de movimiento. Se logra adecuado contraste a nivel de arteria pulmonar y ramas segmentarias. No se observan defectos de llene sugerentes de trombos. Arteria pulmonar a nivel de la bifurcación de calibre normal. Cámaras cardiacas de tamaño normal, sin desviación de septo y con relación VD/VI menor a 1. Árbol tráqueo-bronquial principal permeable. Grandes vasos mediastínicos de trayecto y calibre normal. Como variante anatómica se observa origen de la carótida interna desde tronco braquiocefalico. Pulmones hipo insuflados, con condensación de segmento posterior del LSD, segmentos superior, basal medial y basal posterior del LID. Dos nódulos de 10 mm en el segmento apico posterior del LSI y otro de 16 mm cavitado en el segmento posterior del LSD. Leve derrame pleural derecho. No se observa linfonodos mediastínicos aumentados de tamaño. En cortes de abdomen se observa el hígado disminuido de tamaño, de bordes nodulares con moderada cantidad de líquido peri hepático y peri esplénico. Vesícula con numerosos cálculos calcificados en su interior. Distensión de asas de colon transverso.
Impresión diagnóstica: Examen negativo para tromboembolismo pulmonar. Condensaciones en lóbulos superior e inferior derecho asociado a nódulos cavitados de probable origen inflamatorio-infeccioso. Leve derrame pleural derecho. Signos de daño hepático crónico asociado a moderada ascitis. Colelitiasis.